Tomografía computada de tórax
Descripción de hallazgos: Vía aérea principal permeable. Han disminuido las opacidades pulmonares en vidrio esmerilado a izquierda. Áreas de relleno alveolar periféricas en el lóbulo inferior derecho. Algunos nódulos pulmonares bilaterales, el mayor de 9 mm paracisural derecho. Leve engrosamiento septal en lóbulo medio y lóbulo inferior derecho. Atelectasias subsegmentarias en lóbulo medio, língula y lóbulos inferiores. Derrame pleural izquierdo leve, de mayor cuantía que en estudio previo. Derrame pleural derecho aumentado de cuantía, presentando contornos convexos en su aspecto anterolateral, con burbujas de gas y contenido hipodenso heterogéneo, asociado a engrosamiento y realce de las hojas pleurales. Grandes vasos mediastínicos de calibre conservado. Corazón de tamaño normal. Leve derrame pericárdico. Linfonodos mediastínicos bilaterales e hiliares derechos levemente aumentados de tamaño. Cambios postquirúrgicos en mediastino, con ascenso gástrico al tórax, que se encuentra menos distendido que en estudio previo; presenta una solución de continuidad de aproximadamente 4 mm en el aspecto posterolateral derecho, a nivel del plano de sutura caudal, a la altura de la rama derecha de la arteria pulmonar (imagen 100), comunicando con la espacio pleural derecho. Trayecto fistuloso pleurocutáneo a través de la pared torácica posterolateral derecha. No se observan colecciones mediastínicas delimitadas. Leve cantidad de líquido en la región del hiato diafragmático. Sonda enteral con extremo infradiafragmático.
Impresión diagnóstica: Perforación de estómago ascendido al tórax comunicada al espacio pleural derecho. Derrame pleural y neumotórax tabicado derecho. Leve derrame pleural izquierdo. Fístula pleurocutánea derecha. Linfonodos mediastínicos e hiliares derechos levemente aumentados de tamaño. Nódulos pulmonares bilaterales de naturaleza indeterminada. Leve derrame pericárdico.